Informe de TC de tórax
Hallazgos: Examen limitado por artefacto de movimiento respiratorio. Adecuada opacificación de la arteria pulmonar y sus ramas. Se observa un extenso defecto de llene central que compromete la arteria pulmonar derecha y las ramas segmentarias para los lóbulos superior, medio e inferior. Se reconoce otros defecto de llene endoluminal que compromete la rama lingulares y segmentarias del lóbulo inferior izquierdo. Tronco de la arteria pulmonar de 28 mm de diámetro. Cámaras cardiacas de tamaño conservado, con relación VD/VI < 1. Aorta dilatada y elongada, presentan calibre en su segmento ascendente 31 mm, con placas ateromatosas calcificadas parietales en su cayado. No se observan linfonodos mediastínicos aumentados de tamaño. Superficies pleurales y pericardio sin alteraciones. Árbol traqueo-bronquial principal permeable. No se identifica imágenes de condensación. Atelectasias bibasales, mayor a izquierda. Fractura antigua de cuarto arco costal anterior derecho. Acuñamientos anteriores de 8ª y 11ª vértebras dorsales. Nódulos tiroideos izquierdos hasta 10 mm. En la región mamaria derecha se reconoce aumento de densidad tejido celular subcutáneo e irregularidad del plano dermo-epidérmico.
Impresión: Hallazgos compatibles con extenso tromboembolismo pulmonar agudo en los territorios descritos, sin signos de sobrecarga ventricular. Dilatación aneurismática aórtica y ateromatosis calcificada. Atelectasias bibasales. Acuñamientos anteriores 8ª y 11ª vértebra dorsales. Fractura antigua cuarto arco costal anterior derecho.